Descripción de hallazgos: Arbol tráqueo-bronquial permeable. Pulmones adecuadamente insuflados, sin imágenes de condensación. Pequeño nódulo, de 4,4 mm, redondeado, sin especulaciones y calcificado adyacente a superficie pleural en segmento lateral de lóbulo inferior izquierdo; de características benignas. Sin cambios a examen previo del 09.03.2012. Pequeña atelectasia subsegmentaria basal derecha. Superficies pleurales y pericardio sin alteraciones. Corazón de tamaño normal. Grandes vasos mediastínicos de trayecto y calibre conservado. No se observan linfonodos mediastínicos aumentados de tamaño. Nódulos de Schmorl en discos intervertebrales dorsales.
Impresión: Nódulo estable del lóbulo inferior izquierdo. Examen sin evidencias actuales de diseminación de su enfermedad de base.